TOMOGRAFÍA COMPUTADA DE TÓRAX

HALLAZGOS:
Examen técnicamente adecuado, con buena opacificación de la arteria pulmonar y sus ramas. No se observan defectos de llene en el árbol arterial pulmonar compatibles con trombos. Tronco de la arteria pulmonar de 20 mm de diámetro. Cámaras cardiacas de tamaño conservado, con relación VD/VI <1. Aorta de trayecto y calibre normales. No se observan linfonodos mediastínicos aumentados de tamaño. Superficies pleurales y pericardio sin alteraciones. Árbol traqueo bronquial permeable. No se observan imágenes de condensación. Nódulos sólidos de 7 mm en el segmento posterior del LSD (imagen 70), de 4 y 5 mm el lóbulo medio (imagen 139 y 159). Otro nódulo subpleural de 5 mm en el lóbulo inferior izquierdo (imagen 198). Esqueleto torácico sin lesiones traumáticas ni infiltrativas evidentes.

IMPRESIÓN DIAGNÓSTICA:
Examen sin evidencias de tromboembolismo pulmonar. Nódulos pulmonares bilaterales, inespecíficos.